TC de tórax

Hallazgos:
Artefacto por movimiento respiratorio. Vía aérea principal permeable, con secreciones en la tráquea y bronquio fuente derecho. Tubo traqueal en posición baja, a 18 mm de la carina. Atelectasias en banda en lóbulo inferior derecho y língula. Ha disminuido de tamaño la atelectasia del lóbulo inferior izquierdo y el derrame pleural izquierdo. No se observa nódulos pulmonares de carácter sospechoso ni neumotórax. Grandes vasos mediastínicos permeables y de calibre conservado. Corazón de tamaño normal. No se observa derrame pericárdico. No se observa adenopatías mediastínicas. Algunos linfonodos cervicales inferiores izquierdos levemente aumentados de tamaño, sin cambios. Sonda enteral avanzada a abdomen. Catéter yugular derecho con extremo distal en vena cava superior. No se observa lesiones óseas infiltrativas.

Impresión:
Disminución del derrame pleural izquierdo y de las atelectasias bilaterales.